Tomografía computada de tórax

Descripción de hallazgos:
Se logra adecuada opacificación de la arteria pulmonar, la que es de calibre normal a nivel de su tronco principal. Defectos de llene endoluminal en la rama del lóbulo medio y en la rama del segmento basal medial del lóbulo inferior derecho, compatibles con trombos. Árbol traqueo-bronquial principal permeable. Grandes vasos mediastínicos de trayecto y calibre normal. Pulmones bien insuflados, sin sombras de condensación ni nódulos. No se observa derrame pleural. No se observa linfonodos mediastínicos aumentados de tamaño. Corazón de tamaño normal.

Impresión:
Tromboembolismo pulmonar segmentario, sin signos de sobrecarga ventricular derecha.